Hallazgos:
Vía aérea principal permeable. No se observa focos de condensación ni nódulos pulmonares mayores de 4 mm. No se observa derrame pleural. Grandes vasos mediastínicos permeables. Corazón de tamaño normal. Calcificaciones en el tronco arterial braquio-cefálico. Linfonodos mediastínicos de tamaño normal. Reservorio subcutáneo pectoral izquierdo con catéter con extremo distal en vena innominada. Esqueleto torácico sin lesiones destructivas.

Impresión:
Examen sin evidencia de diseminación de enfermedad de base.